Tomografía computada de tórax
Hallazgos: Examen técnicamente adecuado, con buena opacificación de la arteria pulmonar y sus ramas. No se observan defectos de llene en el árbol arterial pulmonar compatibles con trombos. El tronco de la arteria pulmonar mide 24 mm. Cámaras cardíacas de tamaño aumentado en forma global. Calcificación de arterias coronarias. Grandes vasos mediastínicos de trayecto y calibre normales. Placas calcificadas aisladas en arco aórtico y aorta descendente. No se observan linfonodos mediastínicos aumentados de tamaño. Superficies pleurales y pericardio sin alteraciones. Árbol traqueo-bronquial principal permeable. No se observan focos de condensación. Nódulo pulmonar de 6 mm en segmento basal lateral del lóbulo inferior izquierdo (imagen 245). Nódulo calcificado en el lóbulo inferior izquierdo, benigno. Esqueleto torácico sin lesiones traumáticas ni destructivas. Nódulo hipodenso de 11 mm en el lóbulo tiroideo derecho.
Impresión: Examen sin evidencia de tromboembolismo pulmonar. Cardiomegalia global. Nódulo pulmonar izquierdo de naturaleza indeterminada. Ateromatosis aorto-coronaria. Nódulo tiroideo derecho.